Hallazgos:
Árbol traqueo-bronquial principal permeable. Pulmones adecuadamente insuflados. Áreas de atenuación en vidrio esmerilado con leve engrosamiento septal en el lóbulo superior izquierdo. En el lóbulo inferior derecho se identifican tenues opacidades en vidrio esmerilado, peribroncovasculares. Ascenso del hemidiafragma izquierdo con disminucón de volumen del lóbulo inferior y algunas atelectasias subsegmentarias basales izquierdas. Moderado derrame pleural izquierdo, con densidad en rango líquido, ubicado preferentemente hacia la región más lateral y basal del hemitórax izquierdo. No se observan evidentes engrosamientos pleurales en este examen sin uso de contraste. El tejido adiposo de extrapleural se observa bien delimitado, sin imágenes nodulares. No se identifican alteraciones de la estructura ósea adyacente. Corazón de tamaño normal, pericardio sin alteraciones. Grandes vasos mediastínicos de trayecto y calibre normales. No se observan linfonodos mediastínicos aumentados de tamaño. Esqueleto torácico sin lesiones traumáticas ni infiltrativas evidentes. Cambios degenerativos de la columna dorsal. Imagen hipodensa de aspecto quístico de 14 mm, en el segmento IV A del hígado. Disminución difusa de la densidad hepática, compatible con infiltración grasa.

Impresión:
Focos en vidrio esmerilado de predominio en el lóbulo superior izquierdo, posiblemente de origen inflamatorio. Moderado derrame pleural izquierdo con signos de loculación. Esteatosis hepática difusa.